Hallazgos:
Árbol traqueo-bronquial principal permeable. Extenso foco de relleno alveolar de predominio peribroncovascular central con áreas circundantes de opacidad en vidrio esmerilado que ocupa el lóbulo inferior izquierdo y que se extiende al a través de la cisura mayor el segmento apicoposterior del lóbulo superior izquierdo. El foco determina disminución de calibre del bronquio lobar y los bronquios segmentarios. Han aumentado las atelectasias de la base derecha. Leve derrame pleural bilateral, mayor a izquierda. Nódulo solido en el segmento basal anterior del LID, estable (Imagen 211). Corazón de tamaño normal. Leve derrame pericárdico. Grandes vasos mediastínicos de trayecto y calibre normales. Algunas placas ateromatosas calcificadas aórticas. Persisten algunas adenopatías axilares, en el hilio izquierdo en las porciones visibles del abdomen, de menor tamaño que en examen previo Cambios degenerativos de la columna dorsal y sindesmofitos. Catéter epicutáneo derecho con extremo distal en vena cava superior. Contenido hiperdenso en el lumen vesicular.

Impresión:
Extenso foco de condensación pulmonar izquierdo. Por sus características, considerar infección fúngica angioinvasiva. Leve derrame pleural bilateral. Nódulo sólido del LID, estable. Resto sin cambios significativos.